TC de tórax

Descripción de hallazgos:
Árbol tráqueo-bronquial principal permeables. No se observan focos de condensación. Pequeños nódulos con broncograma aéreo en el segmento superior del lóbulo inferior, mide 3 mm (imagen 119) y en el segmento anterior del lóbulo superior izquierdo de 5 mm (imagen 48). Tres nódulos pulmonares sólidos ubicados, dos de ellos en el segmento apical del lóbulo superior derecho y otro en el segmento basal anterior del lóbulo inferior derecho. Todos los nódulos descritos no han presentado variación de su tamaño. No se identifican otros nódulos. Superficies pleurales sin alteraciones. No se observa derrame pleural. Pericardio sin alteraciones. Corazón de tamaño normal. Calcificaciones coronarias. Grandes vasos mediastínicos de trayecto y calibre conservados. No se observa linfonodos mediastínicos aumentados de tamaño. Esqueleto torácico sin lesiones traumáticas ni infiltrativas.

Impresión:
Pequeños nódulos pulmonares bilaterales de naturaleza indeterminada, sin cambios.